Hallazgos:
Cambios postquirúrgicos de reconstitución de tránsito con una asa colon ascendida al mediastino anterior en situación retroesternal. Tras la administración de medio de contraste oral no se identifica trayectos fistulosos ni colecciones adyacentes a la anastomosis. Tampoco neumomediastino. Árbol traqueo-bronquial principal permeable, persisten secreciones mucosas traqueobronquiales y ocupación endoluminal en bronquio lobar inferior izquierdo, con atelectasia casi completa del LII. Moderado derrame pleural izquierdo, con densidad de agua y sin signos de loculación, de similar cuantía. Resto del examen sin cambios significativos.